Tomografía computada de tórax

Hallazgos:
Árbol tráqueo-bronquial principal permeable, con leve disminución de calibre del bronquio del lóbulo inferior izquierdo secundario a compresión extrínseca por adenopatías hiliares. Persiste imagen endoluminal en el bronquio derecho, midiendo actualmente 6mm. Pulmones bien insuflados, sin imágenes de condensación. Nódulos pulmonares bilaterales, de leve mayor tamaño que en estudio anterior, a modo de ejemplo: Segmento anterior del LSI 14 mm (antes 13 mm). Segmento medial del LM 9 mm (antes 8 mm). Basal posterior del LID 14 mm (antes 13 mm ) Lingular inferior 16 mm (antes 13 mm). Grandes vasos mediastínicos de trayecto y calibre normales. Tronco de arteria pulmonar mide 27mm. Aorta ascendente mide 39 mm. y su porción descendente alcanza los 30mm. presentando placas de ateroma calcificadas en su pared. Adenopatías mediastínicas e hiliares bilaterales, la adenopatía hiliar derecha mide 27 mm y la subcarinal mide 30 mm. Corazón de tamaño normal. No se observa derrame pericárdico. Focos de enfisema paraseptal y centrolobulillar bilaterales.

Impresión:
Nódulo endobronquial y nódulos pulmonares de leve mayor tamaño que en exámenes anteriores. Adenopatías hiliares y mediastínicas de leve mayor tamaño.